Tomografía computada de tórax

Descripción de hallazgos:
Engrosamiento parietal de la vía aérea, con secreciones en la traquea y bronquios de lóbulos inferiores. Impactación mucosa del bronquio del LM que determina atelectasia casi completa del mismo. Hiperinsuflación pulmonar. Marcado enfisema centrolobulillar y paraaseptal de ambos pulmones, de predominio en lóbulos superiores. No se observa imágenes de condensación ni nódulos mayores de 5 mm. Superficies pleurales y pericardio sin alteraciones. Corazón de tamaño normal. Calcificaciones aorto-coronarias. Grandes vasos mediastínicos de trayecto y calibre normales. Placas hipodensas, gruesas e irregulares, y otras calcificadas a nivel del cayado aórtico y aorta descendente. No se observan linfonodos mediastínicos aumentados de tamaño. Esqueleto torácico sin lesiones. Colelitiasis Dilatación de aorta abdominal parcialmente visualizada.

Impresión diagnóstica:
Signos inflamatorios bronquiales con impactación mucosa y atelectasia obstructiva del LM. Enfisema pulmonar. Aterosclerosis aórtica con placas complejas en cayado y aorta descendente. Aneurisma de aorta abdominal.